DESCRIPCIÓN DE HALLAZGOS:
Vía aérea principal permeable. Opacidades en vidrio esmerilado de distribución predominantemente periférica, con compromiso de todos los lóbulos pulmonares. Bandas subpleurales arciformes en los aspectos posteriores de ambos lóbulos inferiores y en la língula. Nódulo pulmonar sólido de 6 mm en el segmento superior del LID (imagen 178) No se identifica derrame pleural. Grandes vasos mediastínicos de trayecto y calibre normal. Corazón de tamaño normal, no se observa derrame pericárdico. Calcificaciones en arterias coronarias. No se identifica adenopatías. No se observa lesiones óseas de aspecto agresivo. Pseudoarticulación entre sexto y séptimo arcos costales posteriores izquierdos. Esteatosis hepática. Mielolipoma suprarrenal izquierdo de 9 mm.

IMPRESIÓN DIAGNÓSTICA:
Hallazgos altamente sugerentes de neumonía por COVID 19. Nódulo pulmonar en LID, indeterminado. Ateromatosis coronaria.